Tomografía computada de tórax

Hallazgos:
Vía aérea principal permeable. Nódulo de 4 mm en el segmento basal posterior del lóbulo inferior derecho (Imagen 236). Nódulo de 5 mm en el segmento lateral del lóbulo medio (Imagen 192). No se observan focos de condensación. Superficies pleurales lisas. No se observa derrame pleural. Corazón de tamaño normal. Grandes vasos del mediastino de calibre normal, permeables. No se observa adenopatías mediastínicas. Dilatación difusa del esófago. No se identifican lesiones traumáticas ni destructivas del esqueleto torácico. Hernias de Bochdalek bilaterales, con contenido adiposo.

Impresión:
Nódulos pulmonares de naturaleza indeterminada.